TC DE TÓRAX
HALLAZGOS: Examen limitado parcialmente por artefacto de movimiento. Árbol tráqueo-bronquial principal permeable. Leve engrosamiento de paredes bronquiales. Algunas bronquiectasias cilíndricas lobares superiores derechas. Se identifica alteración difusa del parénquima pulmonar caracterizada por opacidades reticulares, áreas de relleno alveola, bronquiectasias por tracción, y algunos quistes, de distribución peribroncovascular, sin gradiente apicobasal. Además se observa signos de atrapamiento caracterizados por un patrón en mosaico, que se hacen más evidente en la adquisición en espiración. No se observa panalización. No se observan nódulos sospechosos. Superficie pleural y pericardio sin alteraciones. Corazón de tamaño normal. Calcificaciones del anillo valvular aórtico y moderada calcificación de vasos coronarios. Grandes vasos mediastínicos de calibre y trayecto conservados. Tronco de la arteria pulmonar de 27 mm. Ateromatosis calcificada aórtica y de vasos supraaórticos. Adenopatía paratraqueal inferior derecha de 12 mm. Resto de linfonodos mediastínicos se encuentran prominentes. Esqueleto torácico sin lesiones traumáticas ni infiltrativas evidentes. Pequeña hernia hiatal.
IMPRESIÓN: Enfermedad pulmonar difusa fibrosas, de patrón inconsistente con UIP, en el diagnóstico diferencial considerar neumonía intersticial por hipersensibilidad. Ateromatosis aórtica y de vasos coronarios.